Tomografía computada de tórax

Descripción de hallazgos:
Árbol traqueo-bronquial principal permeable. Engrosamiento bronquial difuso. Enfisema pulmonar centroacinar leve y mínimo paraseptal, de predominio en lóbulos superiores. No se identifican focos de condensación ni nódulos pulmonares sospechosos mayores de 4 mm. Tenues retículo subpleural en ambas bases, inespecífico. Finas bandas atelectásicas basales. Grandes vasos mediastínicos de calibre conservado. Moderada ateromatosis aórtica mixta y de vasos supraaórticos, con algunas placas de superficie irregular en el arco aórtico y segmento torácico descendente. Pericardio sin alteraciones. No se observan derrame pleural. Corazón de tamaño normal. Tenues calcificaciones en vasos coronarios. No se identifican linfonodos mediastínicos mayores de 10 mm. Esqueleto torácico sin lesiones agresivas evidentes. Fractura con hundimiento de la plataforma superior del un cuerpo vertebral. de L1. Calcificaciones en el plano glandular mamario derecho. Pequeño nódulo tiroideo derecho de 4 mm. Sonda enteral con extremo distal infradiafragmático.

Impresión diagnóstica:
Examen sin evidencia diseminación torácica. Enfisema pulmonar. Ateromatosis aortocoronaria y de troncos supraaórticos.